Informe de TC de tórax
Descripción de hallazgos: Árbol tráqueo-bronquial principal permeable, con algunas secreciones traqueales. Múltiples nódulos pulmonares bilaterales de distribución al azar, los cuales han aumentado de tamaño respecto de tomografía previa. A modo de ejemplo, el nódulo del segmento superior del LII que medía 23 mm ahora mide 34 mm y otro peribroncovascular del lóbulo superior izquierdo aumentó de 25 a 27 mm. No se observa focos de condensación. Superficies pleurales y pericardio sin alteraciones. Corazón de tamaño aumentado por dilatación de las cámaras derechas. Calcificaciones coronarias. Grandes vasos mediastínicos de trayecto y calibre normales. Placas calcificadas en el cayado y en aorta descendente. No se observa linfonodos mediastínicos de tamaño aumentado. Esqueleto torácico sin lesiones de carácter destructivo. Cambios postquirúrgicos de tiroidectomía.
Impresión: Aumento significativo en tamaño de los nódulos pulmonares. Ateromatosis aorto-coronaria. Dilatación de cámaras cardíacas derechas.